TC DE TÓRAX
ANTECEDENTES CLÍNICOS: Control de neoplasia testicular operado el año 2014. No se cuenta con estudios previos para comparar.
HALLAZGOS: Tráquea y bronquios permeables. No se observan focos de condensación. Nódulo de 3 mm basal izquierdo (imagen 245) y otro de similar tamaño en el lóbulo inferior derecho (imagen 187). No se observa derrame pleural. Aorta torácica y arteria pulmonar de calibre conservado. Corazón de tamaño normal. No se observan adenopatías hiliares o mediastínicas. Linfonodos cervicales inferiores y axilares normales o párrafo ruptura ósea sin lesiones destructivas o infiltrativas.
IMPRESIÓN: Pequeños nódulos pulmonares inespecíficos, con mayor probabilidad un hallazgo benigno.